Tomografía computada de tórax
Descripción de hallazgos: Árbol traqueo-bronquial principal permeable. Pulmones adecuadamente insuflados, sin imágenes de condensación, ni derrame pleural; con múltiples nódulos pulmonares sólidos bilaterales, de distribución al azar, de hasta 27mm, sin cambios significativos. Mínimo enfisema paraseptal en lóbulos superiores. Imagen nodular hipodensa de 25 x 11mm levemente alargada en su eje cráneo caudal a nivel del mediastino anterior. Grandes vasos mediastínicos de trayecto y calibre conservados. Calcificaciones parietales aórticas y en troncos supraaórticos. Corazón de tamaño normal. Calcificaciones coronarias. No se observan linfonodos mediastínicos aumentados de tamaño. Esqueleto torácico sin lesiones de aspecto agresivo. Hernia hiatal por deslizamiento sin cambios.
Impresión: Imagen nodular hipodenso en el mediastino anterior que puede corresponder a adenopatías Nódulos pulmonares bilaterales compatibles con implantes secundarios. Mínimo enfisema pulmonar. Ateromatosis cálcica aortocoronaria y de troncos supraaórticos.